TC de tórax

Hallazgos:
Tráquea y bronquios principales permeables. Impactación mucosa en bronquios segmentarios del lóbulo superior derecho y lóbulo medio. No observo enfisema pulmonar. Nódulo de 4 mm en la región central del lóbulo superior derecho. Nódulo subpleural de 2 mm en el segmento anterior del lóbulo superior izquierdo. No observo enfisema pulmonar. No observo fibrosis. No hay derrame pleural , superficies pleurales libres. En el mediastino no se ve adenopatías, corazón de tamaño normal. No hay derrame pericárdico.

Impresión diagnóstica:
Discreta alteración difusa de la vía aérea. Diminutos nódulos pulmonares de aspecto indeterminado, eventualmente controlar con tomografía computada en 6 - 12 meses.